Hallazgos: Árbol tráqueo - bronquial principal permeable. Atelectasias parciales de los lóbulos inferiores, mayor a derecha. No se observa focos de condensación ni nódulos de aspecto sospechoso. Superficies pleurales sin alteraciones. No se observa derrame pleural. Corazón de tamaño normal. Calcificaciones en arterias coronarias. Menor tamaño en vena yugular interna y subclavia izquierda, con desarrollo de circulación colateral en la pared torácica. Restantes vasos mediastínicos de calibre conservado. Algunas placas de ateroma parietales aórticas. No se observa linfonodos mediástinicos aumentados de tamaño. No se observa lesiones óseas traumática ni infiltrativas. Sonda enteral con extremo distal avanzada hacia estómago. Nódulo hipodenso en el lóbulo tiroideo izquierdo de 13 mm.
Impresión: Nódulo tiroideo izquierdo. Signos de trombosis venosa crónica yugular y subclavia izquierdas. Ateromatosis aortocoronaria.